Descripción de hallazgos:
Arbol traqueo-bronquial principal permeable. Pulmones adecuadamente insuflados, presenta engrosamiento intersticial con un leve patrón reticular intralobulillar de distribución principalmente basal periférica asociada a algunos focos de vidrio esmerilado, sin evidencias actuales de bronquiectasias, que impresiona compatible con enfermedad iintersticial inicial. No se observan focos de condensación. Nódulo de 5 mm en el LID. Cisura accesoria para el lóbulo superior izquierdo como variante anatómica, resto de pleura y pericardio sin alteraciones. Corazón de tamaño normal. Grandes vasos mediastínicos de trayecto y calibre normales. El tronco de la arteria pulmonar mide 26 mm. Se observan algunas calcificaciones parietales de la aorta torácica a nivel del cayado aórtico y su segmento descendente. También se observa ateromatosis de la ramas descendente anterior de la arteria coronaria izquierda. Linfonodo periesofágico aislado aumentado de tamaño, mide 12 mm. Múltiples fenómenos degenerativos en la columna dorsal baja con aplastamiento del 11° cuerpo vertebral en relación a su aspecto anterior. Puente óseo entre la 4 y 5 costilla izquierda.

Impresión:
Signos compatibles con enfermedad pulmonar intersticial inicial, que puede estar en contexto de una colagenopatía. Aplastamiento del cuerpo vertebral de T11. Pequeño nódulo pulmonar derecho de naturaleza indeterminada. Aterosclerosis aórtica y coronaria.